Descripción de hallazgos: Árbol tráqueo-bronquial principal permeable. Grandes vasos mediastínicos de trayecto y calibre normal. Pulmones bien insuflados, sin imágenes de condensación. Nódulo de 2 mm en segmento apicoposterior izquierdo. Nódulo de 5 mm en segmento medial del medio. Nódulo de 4 mm en el segmento basal lateral del lóbulo inferior derecho. Se observa ademas un nodulo pulmonar calcificado y algunos nodulos menores de 2 mm que impresionan corresponder a impactacion de la via aerea pequeña. No se observa derrame pleural. No se observa linfonodos mediastínicos aumentados de tamaño. Corazón de tamaño normal.
Impresión: Pequeños nódulos pulmonares de naturaleza indeterminada.